Informe de TC de tórax
Hallazgos: Aorta torácica de calibre y trayecto conservados en todos sus segmentos. La aorta ascendente mide 28 mm y la aorta descendente 22 mm. No se observan imágenes de disección, placas de ateroma complejas ni hematomas intramurales. Tronco de la arteria pulmonar de 20 mm de diámetro. Corazón de tamaño normal. Linfonodos paratraqueal derecho de 8 mm de eje menor. Superficies pleurales y pericardio sin alteraciones. Árbol traqueo-bronquial principal permeable. Pulmones adecuadamente insuflados, sin imágenes de condensación ni nódulos. Esqueleto torácico sin lesiones.
Impresión: Examen sin hallazgos patológicos significativos.